Tomografía computada de tórax
Descripción de hallazgos: Tráquea y bronquios principales permeables. Areas de panalización de predominio subpleural periférico con predominio en ambas bases pulmonares, asociado a bronquiectasias y bronquioloectasias por tracción. No se observan nódulos. Corazón aumentado de tamaño. Pericardio sin alteraciones. No se observa derrame pleural. Grandes vasos mediastínicos de trayecto conservado. La aorta ascendente mide 35 mm y la descendente 29 mm, con algunas placas ateromatosas calcificadas en el arco aórtico. Aumento de diámetro de la arteria pulmonar. No se observan linfonodos mediastínicos mayores de 10 mm. Esqueleto torácico sin alteraciones. Incidentalmente se observan divertículos en colon sigmoides, ascendente y descendente en sus porciones visibles, sin signos de complicación. HALLAZGOS Enfermedad pulmonar difusa compatible con patrón UIP. Aumento de diámetro de la arteria pulmonar. Ateromatosis aórtica.